Tomografía computada de tórax
Descripción de hallazgos: Árbol tráqueo bronquial principal permeable. Han regresado los focos de relleno alveolar y vidrio esmerilado presente en estudios anteriores. En este control se observa una pequeña opacidad nodular en el LSD de 5 mm (imagen 36) y un nódulo de nódulo de 4 mm en el segmento lateral de lóbulo medio, con centro radio lúcido y bordes lisos (imagen 85), Pequeñas atelectasias subsegmentarias en LSI. En fase espirativa, no se observan imágenes de atrapamiento aéreo. No es observa derrame pleural ni neumotórax. Corazón de tamaño normal. Vasos mediastínicos de calibre normal. No se identifica linfonodos aumentados de tamaño. Esqueleto torácico sin alteraciones. Glándula tiroides es de densidad heterogénea, aspecto nodular.
Impresión: Regresión de los focos de condensación y del lado visible previamente. Pequeña opacidad nodular en el esmerilado apical derecho y nódulo en el LM, de naturaleza indeterminada.